Tomografía computada de tórax

Hallazgos:
Árbol tráqueo-bronquial principal de calibre normal. Múltiples nódulos pulmonares bilaterales, estables respecto a examen previo. Múltiples opacidades subpleurales, retractiles, de los vértices pulmonares, sin cambios. La imagen nodular de bordes espiculados subpleural derecha descrita en el examen previo, actualmente presenta un menor tamaño, mide 12 mm. Enfisema centrolobulillar y paraseptal de ambos lóbulos inferiores. Cambios posquirúrgicos en el lóbulo superior derecho con leve engrosamiento nodular de la cisura menor, sin cambios. No se observa derrame pleural. No se observa linfonodos mediastínicos mayores a 10 mm. Grandes vasos mediastínicos de trayecto y calibre normales. Calcificaciones parietales aórticas. Corazón de tamaño normal sin derrame pericárdico.

Impresión:
Nódulos pulmonares bilaterales estables. Imagen nodular subpleural basal derecha de leve menor tamaño.